TOMOGRAFÍA COMPUTADA DE TÓRAX
HALLAZGOS: Vía aérea principal permeable. No se observa focos de condensación. Leve enfisema centrolobulillar pulmonar. No se observa nódulos sospechosos ni derrame pleural. Dilatación de la aorta ascendente hasta 41 mm. La aorta y los troncos supraaórticos se encuentran elongados y tortuosos. No se observa placas ateromatosas calcificadas significativas en la aorta ascendente, hay algunas placas en la raíz aórtica. Corazón aumentado de tamaño, con signos de dilatación del VI. Calcificaciones coronarias. No se observa derrame pericárdico. Linfonodos mediastínicos de tamaño normal. Pequeña hernia hiatal por deslizamiento. Esqueleto torácico sin lesiones infiltrativas.
IMPRESIÓN: Ateromatosis coronaria y aórtica. Dilatación de aorta ascendente. Enfisema pulmonar leve. Hernia hiatal.